Tomografía computada de tórax
Hallazgos: Vía aérea principal permeable. Traqueostomía, con extremo distal a 28 mm de la carina. Atelectasia completa de los lóbulos inferiores y parcial de lóbulo medio y lóbulo superior derecho. Moderado derrame pleural derecho y laminar a izquierda. Catéter tipo pigtail con extremo en la región posterolateral basal del espacio pleural izquierdo. No se observa neumotórax. Signos de trombosis venosa braquiocefálica izquierda y de gran parte de la vena cava superior, el flujo venoso llega a través de colaterales mediastínicas y de la pared torácica al sistema ácigos, drenando en la vena cava superior. Placas de ateroma parcialmente calcificadas aórticas y coronarias. Arteria pulmonar permeable y de calibre normal, así como sus ramas principales, Corazón globalmente aumentado de tamaño, leve cantidad de líquido pericárdico. Moderado aumento de densidad del tejido adiposo y líquido en el mediastino anterosuperior y en la región cervical inferior, posiblemente en contexto de cambios postquirúrgicos, sin delimitarse colecciones. No se observa adenopatías mediastínicas. Sonda enteral avanzada a estómago. Esternotomía media, con alambres continuos pero con una separación entre los segmentos óseos de aproximadamente 5 mm, que se encuentra ocupada por gas, el que se extiende escasamente al mediastino anterior. Clips metálicos en el mediastino superior. Signos de edema del tejido adiposo subcutáneo de la pared torácica.